Tomografía computada de tórax

Descripción de hallazgos:
Tráquea y bronquios principales permeables, de calibre normal. En el segmento apicoposterior del lóbulo superior izquierdo y en el segmento superior del lóbulo inferior izquierdo se identifica opacidades nodulares y en banda retráctiles, con pequeñas calcificaciones, compatibles con atelectasia cicatricial, además en región apical derecha se observa calcificación pleura de 12 mm, de aspecto residual. Enfisema centrolobulillar bilateral leve. Nódulos calcificados en la língula y en el segmento superior del LID, benignos. Pequeños nódulos pulmonares sólidos bilaterales de hasta 6 mm. Nódulo en vidrio esmerilado en segmento superior del lóbulo superior derecho, de 9 mm (imagen 70). No se observa derrame pleural ni neumotórax. No se observa linfonodos mediastínicos mayores a 10 mm. Corazón de tamaño normal. Sin derrame pericárdico. Grandes vasos mediastínicos de trayecto y calibre normal. Ateromatosis calcificada en aorta, vasos supraaórticos y coronarios. Cambios degenerativos de columna vertebral. No se observa lesiones infiltrativas del esqueleto torácico.

Impresión:
Pequeño nódulos sólidos pulmonares bilaterales y nódulo subsólido apical derecho, de naturaleza indeterminada. Atelectasia cicatricial del segmento apicoposterior del LSI y segmento superior del LII. Enfisema pulmonar leve. Ateromatosis aórtica y coronaria.